Descripción de hallazgos: Árbol traqueo-bronquial principal permeable. Pulmones sin imágenes de condensación. Algunos nódulos pulmonares bilaterales, el mayor de 4 mm en segmento basal posterior del lóbulo inferior izquierdo, sin cambios al comparar con cortes basales de pulmón en TC de abdomen previas. Áreas hipodensas con menor número de estructuras vasculares a nivel de la región central de los segmentos basales de los lóbulos inferiores. Superficies pleurales y pericardio sin alteraciones. Corazón de tamaño normal. Grandes vasos mediastínicos de trayecto y calibre normales. El tronco de la arteria pulmonar mide 27 mm. Aorta ascendente de 32 mm y aorta descendente de 23 mm. Ateromatosis aortica y coronaria. Linfonodos mediastínicos menores de 10 mm. Esqueleto torácico sin lesiones.
Impresión: Pequeños nódulos pulmonares bilaterales de naturaleza indeterminada, estables en tamaño. Ateromatosis aortica y coronaria.